TC de tórax
Hallazgos: Tráquea y bronquios permeables, de calibre conservado. Parénquima pulmonar de estructura normal. Opacidades hipoventilatorias basales posteriores bilaterales. No se observan focos de condensación ni nódulos mayores de 3 mm. Grandes vasos de trayecto y calibre conservado. Defectos de llene en arterias para los segmentos basales posterior y lateral del lóbulo inferior derecho compatible con trombos. Corazón de tamaño normal. La relación ventrículo derecho-ventrículo izquierdo es mayor de uno. Ateroesclerosis aórtica y de arterias coronarias. Linfonodos hiliares y mediastínicos normales.
Impresión diagnóstica: Examen sin hallazgos sugerente de enfermedad neoplásica pulmonar. Signos de tromboembolismo pulmonar con sobrecarga ventricular derecha. Ateroesclerosis aórtica y coronaria.